TC de tórax

Hallazgos:
Derrame pleural derecho moderado, de mayor cuantía que en examen previo, sin signos de organización. Ha aparecido leve derrame pleural izquierdo. Atelectasias parciales de los lóbulos inferiores y del lóbulo medio, algunas bandas atelectásicas en la língula. Bronquiolectasia focal en el segmento apical del lóbulo superior derecho. Catéter yugular derecho con extremo distal en vena cava superior. Sonda enteral avanzada a abdomen. Leve cantidad líquido pericárdico. Algunas adenopatías paracardíacas bilaterales de hasta 10 mm a derecha y una pequeña adenopatía cervical inferior derecha de 12 mm. El resto del estudio no presenta variaciones.